TC de tórax
Hallazgos: Arteria pulmonar permeable, de calibre normal (23 mm). No se observan defectos de llene sugerentes de tromboembolismo pulmonar. Aorta de calibre normal. Corazón de tamaño normal. No se observa derrame pericardico. No se observan adenopatías mediastínicas. Traquea y bronquios principales permeables. Pequeña condensación atelectásica subsegmentaria en língula. Escasas opacidades mal definidas algunas en vidrio esmerilado en periferia pulmonar, más evidentes en lóbulo medio, que pudieran ser de origen inflamatorio-infeccioso. Nódulo de 9mm en segmento lateral del lóbulo medio y de 3 mm en el segmento superior del lóbulo inferior derecho, de naturaleza indeterminada.
Impresión: Examen sin signos de tromboembolismo pulmonar. Condensacion atelectasica en lingula. Nodulos pulmonares derechos. Tenues opacidades pulmonares perifericas que pudiesen ser de origen infeccioso.